TC de tórax

Descripción de hallazgos:
Aorta torácica de trayecto y calibre conservados, sin imágenes parietales espontáneamente hiperdensas ni flap de disección. Placas de ateroma parietales parcialmente calcificadas. Las medidas de la raíz de la aorta son las siguientes (en mm): · Plano valvular: 26. · Región sinusal: 36 · Unión sinotubular: 34 · Aorta ascendente: 35 · Aorta descendente: 26. Aumento de calibre del tronco de la arteria pulmonar, mide aproximadamente 35 mm. Corazón de tamaño conservado. Extensas calcificaciones en arterias coronarias y en plano valvular aórtico. Leve engrosamiento de los velos valvulares mitrales. No se observa derrame pericárdico. Linfonodos mediastínicos de tamaño normal, algunos con calcificaciones. Vía aérea principal permeable. No se observa imágenes de condensación. Opacidades en vidrio esmerilado pulmonar bilaterales de distribución en parche y con algunas áreas parenquimatosas de menor densidad, dando un patrón de atenuación en mosaico. No se observa derrame pleural ni neumotórax. Leve dilatación de la vía biliar extrahepática.

Impresión:
Algunos signos de hipertensión pulmonar. Ateromatosis cálcica aórtica y arterias coronarias. Valvulopatía aórtica.